Antecedentes:
Neoplasia de páncreas. Control.

Descripción de hallazgos:
Tráquea y bronquios permeables. No se observan focos de condensación o nódulos sospechosos. Banda atelectásicas subsegmentarias basales. Arteria pulmonar de calibre conservado. En el territorio vascular pulmonar no se observan trombos. Aorta ascendente levemente aumentada de calibre, mide hasta 42 mm. Placas de ateroma en la pared aórtica y en arterias coronarias. Corazón de tamaño normal. No se observan adenopatías hiliares o mediastínicas. Estructura ósea sin lesiones destructivas o infiltrativas.

Impresión:
Examen sin hallazgos sugerentes de diseminación en el tórax.